TC DE TÓRAX
DESCRIPCIÓN DE HALLAZGOS: Adecuada opacificación de arteria pulmonar, la que se observa de calibre normal a nivel de su tronco principal (28mm). Defecto de llene en las rama para el lóbulo medio en su bifurcación, en la rama para el segmento anterior del lóbulo superior derecho, basal medial del inferior derecho y lingular del lóbulo inferior izquierdo. Traquea y bronquios principales permeables. Pulmones regularmente insuflados No se observa derrame pleural. Fenómenos hipoventilatorios y signos de disminución de volumen en ambas bases. Banda atelectásica en el ápice pulmonar derecho. No se observa derrame pleural ni neumotórax. Linfonodos mediastínicos, paratraqueales y paraaórticos de tamaño dentro de límites normales. Aorta y coronarias con múltiples calcificaciones parietales. Corazón aumentado de tamaño en forma global, sin signos de derrame pericárdico. Relación entre ventrículo derecho / izquierdo menor a uno. Nodulo tiroideo, mide 10 mm., en lóbulo derecho.
IMPRESIÓN DIAGNÓSTICA: Tromboembolismo pulmonar de ramas segmentarias bilaterales según lo descrito, sin signos actuales de sobrecarga ventricular derecha ni hipertensión pulmonar. Fenómenos atelectásicos en bases y ápice pulmonar derecho Ateromatosis cálcica aórtica y de las coronarias. Cardiomegalia Nodulo tiroideo derecho.